Tomografía computada de tórax
Hallazgos: Árbol traqueo-bronquial principal permeable. No se observan imágenes de condensación. En el segmento apical del lóbulo superior derecho se observan 4 nódulos subsólidos de hasta 5 mm, de aspecto indeterminado. Atelectasias subsegmentarias en el aspecto posterior de ambos lóbulos inferiores. Superficies pleurales y pericardio sin alteraciones. Corazón de tamaño normal. Grandes vasos mediastínicos de trayecto y calibre normales. No se observan linfonodos mediastínicos aumentados de tamaño. Esqueleto torácico sin lesiones traumáticas ni infiltrativas evidentes.
Impresión: Pequeños nódulos subsólidos en el lóbulo superior derecho, de aspecto indeterminado.